TC de tórax
Descripción de hallazgos: Árbol tráqueo-bronquial principal permeable. Grandes vasos mediastínicos de trayecto y calibre normal. Escasas placas calcificadas en las paredes aorticas. Pulmones de volumen conservado. Nodulo de 3 mm de diámetro en el segmento anterior del lobulo superior izquierdo. No se observa derrame pleural. No se observa linfonodos mediastínicos aumentados de tamaño. Corazón de tamaño normal.
Impresión diagnóstica: Pequeño nodulo pulmonar de naturaleza indeterminada en el lobulo superior izquierda. Ateromatosis calcica aortica.